Descripción de hallazgos:
Árbol traqueo-bronquial principal permeable. Masa pulmonar del segmento superior del lóbulo inferior izquierdo, con centro necrótico, que mide 42 x 49mm, tenue aumento de la densidad del parénquima adyacente, podría corresponder a compromiso regional. Linfoadenopatías hiliares ipsilaterales, paratraqueales izquierdas, pre e infra carinales y adyacentes al bronquio fuente derecho. Superficies pleurales y pericardio sin alteraciones. Corazón de tamaño normal. Grandes vasos mediastínicos de trayecto y calibre normales. Esqueleto torácico sin lesiones. Hernia hiatal por deslizamiento, contiene un pequeño segmento del fondo gástrico.

Impresión diagnóstica:
Masa pulmonar izquierda de aspecto neoplásico, con adenopatías mediastínicas e hiliares según lo descrito. Hernia hiatal por deslizamiento.